TC de tórax
Hallazgos: Se logra adecuado contraste a nivel de arteria pulmonar y ramas segmentarias. No se observan defectos de llene sugerentes de trombos. Arteria pulmonar a nivel de la bifurcación de calibre normal, mide 26 mm. Cámaras cardiacas de tamaño normal, sin desviación de septo y con relación VD/VI menor a 1. Tráquea y bronquios fuentes principales permeables. En relación al lóbulo inferior izquierdo se observa una masa pulmonar, central, que compromete y estenosa el bronquio principal para el lóbulo inferior derecho determinando una consolidación de los segmentos basales mediales, posteriores y laterales. Dicha imagen se asocia a engrosamiento nodular y retracción de la pleura ipsilateral, con nódulos de hasta 13 mm y derrame pleural denso (60 UH). Engrosamiento lineal del intersticio vascular bilateral, pero mayor a izquierda. Bronquiectasias cilíndricas en el segmento medial del lóbulo medio. Enfisema paraseptal y centrolobulillar de predominio en el lóbulo superior derecho. Numerosas adenopatías de hasta 18 mm subcarinales, paratraqueales inferior y superior bilaterales, paraaórticas y de la grasa epicárdica. Grandes vasos mediastínicos de trayecto y calibre normal. Ateromatosis aórtica.
Impresión: Examen negativo para tromboembolismo pulmonar. Masa pulmonar derecha que determina estenosis del bronquio para el lóbulo inferior derecho y condensación para el mismo lóbulo, asociada a engrosamiento nodular y derrame pleural ipsilateral, engrosamiento del intersticio vascular del pulmón izquierdo sugerente de linfangitis y múltiples adenopatías mediastínicas. Bronquiectasias cilíndricas del lóbulo medio. Leve enfisema bilateral.